TOMOGRAFÍA COMPUTADA DE TÓRAX

HALLAZGOS:
Árbol tráqueo-bronquial principal permeable. Grandes vasos mediastínicos de trayecto y calibre normal. Pulmones bien insuflados, sin imágenes de condensación. Nódulo subpleural de 3 mm en segmento anterior del LSI, sin variaciones significativas respecto de examen previo. No han aparecido nuevos nódulos. No se observa derrame pleural. No se observa linfonodos mediastínicos aumentados de tamaño. Corazón de tamaño normal.

IMPRESIÓN:
Nódulo subpleural izquierdo sin variaciones significativas respecto a examen anterior.